Tomografía computada de tórax
Hallazgos: Árbol traqueobronquial principal permeable. Algunos focos de vidrio esmerilado bibasales. Pequeñas atelectasias pasivas en el aspecto declive del lóbulo inferior derecho. No se observan nódulos sospechosos. Moderado derrame pleural derecho y leve izquierdo. Corazón de tamaño normal. Pericardio sin alteraciones. Grandes vasos mediastínicos de trayecto y calibre normales. Ateromatosis aortocoronaria. No se observa linfonodos mediastínicos aumentados de tamaño. No se aprecia lesiones óseas traumáticas ni destructivas.
Impresión: Foco de vidrio esmerilado bibasales asociado a derrame pleural bilateral. Ateromatosis aortocoronaria.